TOMOGRAFÍA COMPUTADA DE TÓRAX
HALLAZGOS: Árbol traqueobronquial principal permeable. Estructuras vasculares mediastínicas sin alteraciones. No se observa linfonodos mediastínicos aumentados de tamaño. Cámaras cardiacas de tamaño normal. No se observa derrame pericárdico. No se observa derrame pleural. Pulmones de volumen conservado. Nódulo de 3 mm de diámetro periférico en el segmento basal lateral del lobulo inferior izquierdo. Dos nódulos intraparenquimatosos de 3 mm en el segmento anterior del lobulo superior izquierdo. No se observa foco de condensación.